TC de tórax
Hallazgos: Árbol traqueo-bronquial principal permeable. No se observa focos de condensación. Nódulos pulmonares de 4 mm en segmento apicoposterior del lóbulo superior izquierdo (imagen 41) y dos en el segmento anterior del mismo lóbulo (im 51 y 55). Nódulos de 5 y 3 mm en segmento anterior de lóbulo superior derecho (imágenes 71 y 81). Nódulo sólido de 9 mm en el lóbulo medio (imagen 142). Nódulo de 4 mm en el segmento superior del lóbulo inferior izquierdo (imagen 144). Atelectasias subsegmentarias en los lóbulos inferiores. Derrame pleural bilateral laminar. Corazón de tamaño normal. No se observa derrame pericárdico. Calcificación de arteria coronaria. El tronco de la arteria pulmonar mide 31 mm. Resto de grandes vasos mediastínicos de trayecto y calibre normales. Defectos de llene centrales en rama para el segmento basal posterior del lóbulo inferior derecho, con extensión a ramas subsegmentarias, compatibles con trombos, en este estudio no angiográfico. Linfonodo de 5 mm en cadena mamaria interna derecha. Adenopatías cervicales inferiores izquierdas de hasta 21 mm. Algunos linfonodos axilares bilaterales menores de 10 mm. Esqueleto torácico sin lesiones traumáticas ni destructivas. Pequeña costilla cervical izquierda, como variante anatómica. Nódulos tiroideos de hasta 9 mm. Hernia hiatal por deslizamiento.
Impresión diagnóstica: Tromboembolismo pulmonar segmentario y subsegmentario basal derecho de aspecto agudo. Adenopatías cervicales inferiores izquierdas y mamaria interna derecha. Nódulos pulmonares bilaterales de naturaleza indeterminada. Derrame pleural bilateral laminar. Dilatación del tronco de la arteria pulmonar. Ateromatosis coronaria. Nódulos tiroideos. Hernia hiatal.